TC de tórax
Hallazgos: Árbol traqueo bronquial principal permeable. No se observa foco de condensación. Nódulo poligonal de 7 mm, el otro ovalado que impresionan ubicados en la cisura menor, con mayor probabilidad linfonodos. Superficie pleural y pericárdica sin alteraciones. No hay derrame pleural. Tamaño cardiaco de tamaño normal. Grandes vasos mediastínicos son de trayecto y calibre conservado. Arteria aorta ascendente mide 28 mm, la descendente 21 y el tronco de la arteria pulmonar 24 mm. Linfonodos hiliares y mediastínicos normales Esqueleto óseo sin alteraciones.
Impresión: Examen sin hallazgos significativos.